Informe de TC de tórax
Hallazgos: Arbol traqueobronquial principal permeable. Pulmones adecuadamente insuflados, sin imágenes de condensación. Bandas atelectásicas en lóbulo medio. No se observa nódulos pulmonares mayores de 5 mm. Pequeños focos de engrosamiento pleural apical posterior derecho. No se observa derrame pleural. Grandes vasos mediastínicos de calibre y trayecto normales. Ateromatosis cálcica aórtica. Corazón de tamaño normal. No se observan linfonodos mediastínicos aumentados de tamaño. Dilatación del tercio medio del esófago. Aumento de tamaño de la glándula tiroides, con algunos nódulos hipodensos de 15 mm a izquierda y leve extensión al mediastino anterosuperior. Esqueleto torácico sin lesiones.
Impresión: Dilatación del esófago medio. Bocio nodular. Ateromatosis cálcica aórtica.